TC de tórax
Antecedentes clínicos: Obs atelectasias.
Hallazgos: Examen tomado en espiración. Secreciones en la tráquea. Leve derrame pleural bilateral simétrico, sin signos de tabicación. Atelectasia pasiva en lóbulos inferiores en relación al derrame. Bandas atelectásicas subsegmentarias basales posteriores bilaterales. No se observan focos de condensación. Aorta torácica de trayecto y calibre conservado. Aumento de calibre del tronco de la arteria pulmonar, mide 32 mm. Corazón aumentado de tamaño a expensas de las cavidades izquierdas. Leve cantidad de líquido pericárdico. Vía venosa en vena cava superior. No se observan adenopatías hiliares o mediastínicas. Sonda enteral avanzada al abdomen. Estructura ósea sin lesiones destructivas o infiltrativas.
Impresión: Leve derrame pleural bilateral. Atelectasias pasivas basales y bandas atelectásicas subsegmentarias. Cardiomegalia. Aumento de calibre del tronco de la arteria pulmonar.